DESCRIPCIÓN DE HALLAZGOS: Examen técnicamente adecuado, con buena opacificación de la arteria pulmonar y sus ramas. No se observan defectos de llene en el árbol arterial pulmonar compatibles con trombos. Tronco de la arteria pulmonar de 24 mm de diámetro. Cámaras cardiacas de tamaño conservado, con relación VD/VI < 1. Grandes vasos mediastínicos sin alteraciones. No se observan linfonodos mediastínicos aumentados de tamaño. Superficies pleurales y pericardio sin alteraciones. Árbol traquebronquial principal permeable. Extensa condensación del LM. Condensación de menor tamaño del segmento superior del LID. Cambios de aspecto cicatricial en lóbulo superior derecho. Esqueleto torácico sin lesiones.
IMPRESIÓN: Examen sin evidencias de tromboembolismo pulmonar. Condensación del LM y otra en segmento superior del LID. Cambios aspecto cicatricial en LSD.